HALLAZGOS:
Se logra adecuado contraste a nivel de arteria pulmonar y ramas segmentarias. No se observan defectos de llene sugerentes de trombos. Arteria pulmonar a nivel de la bifurcación de calibre aumentado, mide hasta 34 mm. Se acompaña de tortuosidad de las arterias a nivel parenquimatoso. Cámaras cardiacas de tamaño aumentado, la aurícula izquierda mide 89 mm, la aurícula derecha mide 65 mm y el septo interventricular mide hasta 19 mm. Se observa reflujo del medio contraste hacia las venas suprahepáticas. La aorta presenta múltiples placas de ateroma calcificadas. Mide 37 mm en su porción ascendente. Árbol tráqueo-bronquial principal permeable. Pulmones sin focos de condensación. Opacidades reticulares periféricas y basales posiblemente por hipoventilación. No se observa derrame pleural. No se observa linfonodos mediastínicos aumentados de tamaño.

IMPRESIÓN DIAGNÓSTICA:
Examen negativo para tromboembolismo pulmonar. Cardiomegalia con engrosamiento del septo interventricular. Signos de hipertensión pulmonar.